Tomografía computada de tórax

Hallazgos:
Drenaje pleural izquierdo con su extremo distal en el tercio superior. Neumotórax residual laminar a izquierda. No se observa bulas en pulmón izquierdo. Bronquiectasias varicosas y quísticas en el segmento anterior del lóbulo superior derecho, asociadas a enfisema paraseptal y paracicatricial.. Foco de condensación con componente atelectásico en el segmento basal posterior del lóbulo inferior izquierdo. Banda atelectásica subsegmentaria en el lóbulo inferior derecho. Aumento de grosor de la paredes bronquiales en ambos pulmones. En ambos lóbulos inferiores y particularmente a derecha se observan áreas de baja atenuación y con escasos elementos vasculares de menor calibre. Nódulo sólido de 11 mm diámetro en el núcleo lóbulo inferior izquierdo, cercano al bronquio del segmento basal anteromedial (imagen 184). Tráquea y bronquio principal permeable. Estructuras vasculares mediastínicas de trayecto y calibre normales. Escasas placas calcificadas en la pared aórtica. Corazón de tamaño normal. Pericardio fino. Calcificaciones dentro de la arteria coronaria. Placa de engrosamiento pleural paravertebral y periférica en hemitórax derecho, con pequeñas calcificaciones..

Impresión:
Neumotórax laminar residual izquierdo. Bronquiectasias en segmento anterior de lóbulo superior derecho, con enfisema asociado. Enfermedad de la vía aérea con engrosamiento parietal y signos indirectos de bronquiolitis constrictiva. Nódulo sólido de naturaleza indeterminada en el lóbulo inferior izquierdo. Ateromatosis aórtica y coronaria. Placas pleurales en hemitórax derecho